TC DE TÓRAX
DESCRIPCIÓN DE HALLAZGOS: Árbol tráqueo-bronquial principal permeable. Aorta y arteria pulmonar de calibre y trayecto normal. Placas ateromatosas calcificasas y no calcificadas en aorta y vasos supraaórticos. Prótesis valvular aórtica. Pulmones de volumen normal, sin imágenes de condensación ni nódulos. No se observa derrame pleural. No se observa linfonodos mediastínicos aumentados de tamaño. Corazón de tamaño normal. Nodulo tiroideo hipodenso de 7 mm en el lóbulo izquierdo.
IMPRESIÓN: Ateromatosis calcica aórtica. Pequeño nódulo tiroideo.